Tomografía computada de tórax

Hallazgos:
Examen técnicamente limitado por artefacto de movimiento. Arbol tráqueo bronquial principal permeable. No se observan focos de condensación ni nódulos mayores de 4 mm No se identifica derrame pleural. Tamaño cardíaco aumentado a expensas de cavidades izquierdas, en particular de la aurícula izquierda. Calcificaciones a nivel de la válvula mitral. Grandes vasos mediastínicos de trayecto y calibre conservados. Calcificaciones en el arco aórtico. Linfonodos mediastínicos de tamaño conservado. Se identifica algunos linfonodos prominentes subcarinales que llegan a medir 9 mm. y un pequeño linfonodo para-cardíaco derecho con un diámetro menor de 3 mm. Nódulo calcificado de 6 mm. en la mama derecha. Imágenes focales hipodensas, inespecíficas en cuerpo vertebral de T7, T6, en los elementos posteriores de T9.

Impresión:
Cardiomegalia a expensas de aumento de tamaño de cavidades izquierdas. Valvulopatía mitral. Ateromatosis cálcica aórtica.